Informe de TC de tórax
Hallazgos: Adecuada opacificación del tronco de la arteria pulmonar y sus ramas. No se observan defectos de llenado sugerentes de trombos. El tronco de la arteria pulmonar alcanza 25mm de diámetro. El calibre de las arterias bronquiales se encuentra dentro del rango normal. La relación entre el diámetro del ventrículo derecho y el ventrículo izquierdo es menor a 1. No se observan adenopatías mediastínicas, derrame pericárdico ni derrame pleural. No se observan focos de condensación pulmonar. Pequeños nódulos calcificados del segmento anterior del lóbulo superior derecho, de aspecto benigno. Tiroides aumentada de tamaño con imágenes hipodensas bilaterales redondas de hasta 9 mm a derecha.
Impresión diagnóstica: Examen sin evidencia de TEP. Nódulos tiroideos que pueden ser caracterizados con ultrasonido. Pequeños nódulos pulmonares derechos de aspecto benigno.